HALLAZGOS: Vía aérea principal permeable. Leve engrosamiento septal y del intersticio axial pulmonar bilateral, asociado a algunas opacidades en vidrio esmerilado peribroncovasculares en el lóbulo inferior derecho. Focos de relleno alveolar nodulares de distribución predominantemente peribroncovascular y periféricas en el lóbulo superior derecho, lóbulo inferior izquierdo y lóbulo superior izquierdo. Fenómenos atelectásicos en la periferia de los lóbulos inferiores. Derrame pleural laminar derecho. No se observa neumotórax. Grandes vasos mediastinicos de calibre conservado. Calcificaciones en el plano valvular aórtico. No se demuestra angrosamientos o aneurismas paravalvulares. Aumento de dimensión del ventrículo izquierdo hasta 7 cm. Leve cantidad de líquido pericárdico. Linfonodos axilares derechos de hasta 13 mm e hiliares bilaterales de hasta 4 mm. Pequeña hernia hiatal por deslizamiento.
IMPRESIÓN: Focos de relleno alveolar de predominio peribroncovascular bilaterales, posiblemente de naturaleza infecciosa. Edema intersticial pulmonar bilateral. Dilatación del ventrículo izquierdo. Signos de valvulopatía aórtica. Atelectasia parcial de los lóbulos inferiores. Derrame pleural laminar derecho. Adenopatías axilares derechas e hiliares bilaterales.